TC DE TÓRAX

HALLAZGOS:
Árbol traqueobronquial principal permeable. En la región central del lóbulo superior derecho comprometiendo principalmente el segmento posterior se encuentra un foco de relleno alveolar con broncograma aéreo marginado por un área de aumento de la densidad del parénquima en vidrio esmerilado. Pequeña banda atelectásica lingular inferior y en ambas bases. No observo otros focos de condensación. No observo signos de enfermedad intersticial. No hay derrame pleural. En el mediastino no se observa adenopatías. Grandes vasos mediastínicos de calibre y trayecto normal. El corazón es de tamaño normal. No hay derrame pericárdico.

IMPRESIÓN:
Lesión parenquimatosa pulmonar caracterizada fundamentalmente por un foco de condensación, como primera posibilidad diagnóstica se plantea una neumonía, la presencia de un halo en vidrio esmerilado plantea también en el diagnóstico diferencial una lesión hemorrágica pulmonar ¿vasculitis? Se sugiere control radiológico de hasta completa resolución.